Tomografía computada de tórax

Descripción de hallazgos:
Corazón de tamaño normal. Catéter ingresando por vena cava inferior, con extremo distal a nivel del techo de la aurícula derecha. Calcificaciones moderadas de arterias coronarias y arco aórtico. No se observan flujo y hay presencia de calcificaciones, lo que sugiere trombosis crónica en la vena cava superior, extensa red de colaterales mediastínicas y por pared torácica anterior. Pericardio fino y sin derrame ni calcificaciones. Tráquea y bronquios principales permeables. Atelectasia parcial del lóbulo inferior izquierdo. No observo foco de consolidación parenquimatosa pulmonar. Adenopatía prevascular, en ambos hilios pulmonares, y mediastino subcarinal de hasta 12 mm, no confluentes.

Impresión:
Signos de trombosis crónica de vena cava superior. Adenopatías mediastínicas posiblemente reactivas. Ateromatosis aortocoronaria. No se demostró presencia de hematoma intratorácico.